TC de tórax

Descripción de hallazgos:
Árbol tráqueo-bronquial principal permeable. Grandes vasos mediastínicos de trayecto y calibre normal. Pulmones bien insuflados, sin imágenes de condensación. Pequeños nódulos de ubicación subpleural a nivel de la cisura mayor izquierda y en los segmentos basales posteriores del lóbulo inferior izquierdo. Pequeño quiste enfisematoso de 9 mm en lóbulo superior izquierdo. No se observa derrame pleural. Múltiples adenopatías a nivel cervical baja, supraclavicular izquierdo, mediastinico, algunas de las cuales confluyen a nivel suproartico y paratraqueal, adenopatias a nivel paraesofágico, que improntan la pared posterior del esofago. Adenopatias paraorticas bajas, cercanas al hiato. Corazón de tamaño normal.

Impresión:
Hallazgos compatibles con síndrome linfoproliferativo, con masas de adenopatias cervical baja, supraclavicular y mediastínicas. Pequeños nódulos pulmonares izquierdos de aspecto inespecífico.